Tomografía computada de tórax

Hallazgos:
Traquea y bronquios principales permeables, de calibre normal. Se observan múltiples nódulos de aspecto sólido bilaterales. Se miden algunos de mayor tamaño: Anterior del LSD: 19 mm. Basal medial del LID: 23 mm Apicoposterior LSI: 20 mm. Basal anteromedial: 21 mm. No se observa imagen de condensación ni derrame pleural. Grandes vasos de trayecto conservado. Aorta ascendente de calibre aumentado, mide 41 mm y la descendente mide 24 mm. El tronco de la arteria pulmonar se encuentra aumentado de calibre, mide 29 mm. Corazón levemente aumentado de tamaño. Pericardio sin alteraciones. Linfonodos mediastínicos, hiliares, parietales sin alteraciones. Lesiones focales hepáticas. Nódulo sólido suprarrenal derecho de 30 mm. Masas paraaórticas abdominales. Lesión focal renal derecha. Cambios quirúrgicos mamario derechos.

Impresión diagnóstica:
Nódulos pulmonares sólidos múltiples compatibles con implantes secundarios. Aorta ascendente levemente aumentada de calibre. Compromiso abdominal de aspecto secundario.